Tomografía computada de tórax

Hallazgos:
Examen técnicamente adecuado, con buena opacificación de la arteria pulmonar y sus ramas. No se observan defectos de llene endovasculares en el árbol arterial pulmonar compatibles con trombos. Tronco de la arteria pulmonar de 24 mm de diámetro. Relación VD/VI < 1. Restantes vasos mediastínicos sin alteraciones. No se observan linfonodos mediastínicos aumentados de tamaño. Corazón de tamaño normal. Leve derrame pericárdico. Persiste el leve neumomediastino anterior en disminución, asociado a discreto aumento de densidad del tejido adiposo y líquido laminar, sin cambios. Árbol traqueo-bronquial principal permeable. Ascenso diafragmático derecho asociado a ccondensación y atelectasia completa del lóbulo inferior y parcial del segmento posterior del lóbulo superior derecho, sin cambios. Atelectasias subsegmentarias del lóbulo inferior izquierdo también sin cambios. Persiste el leve derrame pleural derecho de leve mayor cuantía que en examen previo, con algunos contornos convexos, asociado a neumotórax leve. Drenaje pleural derecho con extremo en el receso costofrénico póstero-inferior. Fractura no desplazada del arco anterior de la 4° costilla derecha.

Impresión:
Examen sin evidencias de tromboembolismo pulmonar. Derrame pleural derecho de leve mayor cuantía y con algunos signos de complicación. Resto sin cambios significativos.